Hallazgos: Tráquea y bronquios principales permeables. Bronquiectasias en base pulmonar izquierda y língula con imágenes de impactación mucosa de la vía aérea distal. Las bronquiectasias en lóbulo medio se asocian a pérdida de volumen. En lóbulos superior e inferior derechos y en menor medida en lóbulo medio, se observa ocupación y dilatación de bronquios subsegmentarios por contenido, siendo mayores en tamaño y número en segmentos basales lateral e inferior. Si bien algunas de estas imágenes son de morfología alargada o muestran calcificaciones, otras presentan morfología nodular. La de mayor tamaño de 19mm se ubica en el segmento basal posterior derecho y muestra una calcificación lineal en su espesor. No identifico focos de condensación. Tenues opacidades peribronquiales en el segmento medial del lóbulo medio. Quiste aéreo aislado basal izquierdo de 11 mm. Tronco de la arteria pulmonar de calibre normal, mide 27 mm. Aorta torácica con calcificaciones parietales al igual que los troncos vasculares supraaórticos. Corazón de tamaño normal. Calcificaciones en vasos coronarios y en el plano valvular aórtico. Pericardio fino, sin derrame. No se observa derrame pleural. Defecto diafragmático postero lateral derecho, con herniación parcial de la cúpula hepática y del riñón derecho, sin signos de complicación. Linfonodos mediastínicos menores de 10 mm. Esqueleto torácico sin lesiones agresivas. Cambios degenerativos de la columna dorsal.
Impresión: Signos inflamatorios de la vía aérea, bronquiectasias y numerosos imágenes de broncoceles en campo pulmonar derecho, algunos de morfología algo nodular, considerar controlar. Pequeños nódulos centrolobulillares en segmento medial del lóbulo medio, pudieran corresponder a bronquiolitis infecciosa. Ateromatosis aorto -coronaria y de vasos supraaórticos. Hernia diafragmática derecha, sin signos de complicación.